TC de tórax

Hallazgos:
Prótesis de aorta ascendente con válvula aórtica protésica. Trombo luminal periférico en aorta ascendente, anterior, distal al nacimiento de la coronaria derecha, que no disminuye significativamente el lúmen. Anillos de sutura bien delimitados. No se observan formaciones aneurismáticas, zonas estenóticas ni signos de disección. Cayado aórtico y aorta descendente de aspecto normal. Medidas de la aorta: Segmento Medida (mm) Anillo valvular aórtico 22 Porción sinusal 38 Unión sino-tubular 31 Aorta ascendente proximal 28 Aorta ascendente distal 28 Arco aórtico transverso 21 Arco aórtico distal 22 Istmo 22 Aorta descendente 21 Aorta infradiafragmática 20 Prótesis valvular aórtica sin alteraciones evidentes por este método. Gruesa calcificación perivalvular. Tronco de la arteria pulmonar de 22 mm de diámetro, sin defectos luminales sugerentes de trombos en ramas principales ni segmentarias. Corazón de tamaño normal. Presencia de electrodos de estimulación miocárdica. No se observan adenopatías mediastínicas ni hiliares. No hay evidencia de derrame pleural o pericárdico. Árbol traqueo-bronquial principal permeable. Pulmones regularmente insuflados, con opacidad reticular en segmentos posteriores, dado probablemente por hipoventilación. No se observan focos de condensación. No se identifican nódulos pulmonares mayores a 4 mm. Suturas metálicas de cerclaje esternal continuas. Cable de estimulación epicárdica.

Impresión:
Prótesis del segmento ascendente de la aorta torácica, con trombo luminal periférico. Prótesis valvular aórtica de morfología conservada.